INFORME DE TC DE TÓRAX

HALLAZGOS:
Vía aérea principal permeable, con algunas secreciones en el lumen de la tráquea. Tubo endotraqueal con extremo a 36 mm de la carina. Opacidades parenquimatosas en vidrio esmerilado en los lóbulos inferiores, de distribución en parche y de predominio periférico, con algunas áreas de relleno alveolar y atelectasias subsegmentarias. Nódulo de 4 mm en el segmento anterior del lóbulo superior derecho. Pequeños nódulos calcificados en el lóbulo inferior derecho menores de 4 mm. Nódulo calcificado de 15 mm en el segmento superior del lóbulo inferior derecho. No se observan derrame pleural. Grandes vasos mediastínicos de calibre conservado, con placas de ateroma parietales aórticas calcificadas. Corazón de tamaño normal. Calcificaciones en arterias coronarias. Leve cantidad de líquido pericárdico. Linfonodos mediastínicos de tamaño normal. Sonda enteral con extremo infradiafragmático. Catéter venoso subclavio izquierdo con extremo en vena cava superior. Fracturas costales antiguas.

IMPRESIÓN DIAGNÓSTICA:
Escasas opacidades en vidrio esmerilado y de relleno alveolar en los lóbulos inferiores, que pueden ser de origen inflamatorio. Bandas atelectásicas subsegmentarias basales. Ateromatosis cálcica aórtica y de arterias coronarias.